Descripción de hallazgos:
Árbol tráqueo-bronquial principal permeable. Grandes vasos mediastínicos de trayecto y calibre normal. Pulmones bien insuflados, sin imágenes de condensación. Pequeño nódulo de 4 mm. en el LSI sin cambios. No han aparecido otros nódulos No se observa derrame pleural. No se observa linfonodos mediastínicos aumentados de tamaño. Corazón de tamaño normal. Reservorio de quimioterapia, en tejido subcutáneo del hemitórax superior izquierdo, con catéter que ingresa por vena subclavia con extremo distal en vena cava superior.

Impresión diagnóstica:
Pequeño nódulo pulmonar izquierdo sin cambios.